Hallazgos: Examen con artefacto de movimiento respiratorio en las bases pulmonares. Tráquea y bronquios principales permeables. Atelectasias lineales bilaterales bibasales y atelectasias parciales de segmentos posteriores del LID. Atelectasia del segmento basal lateral del LII, de leve menor tamaño que en estudio previo. No han aparecido focos de condensación. Nódulo pulmonar solido en el segmento medial del lóbulo medio, de 5 mm (imagen 210), sin cambios. No han aparecido otros nódulos. No se identifica derrame pleural. Corazón de tamaño normal, sin derrame pericárdico. Grandes vasos mediastínicos de trayecto y calibre normales. En particular, la arteria pulmonar mide 27 mm. No se observan linfonodos mediastínicos aumentados de tamaño. Tiroides aumentada de tamaño a expensas de su lóbulo derecho, que presenta un nódulo de aproximadamente 42 mm de diámetro. Sonda enteral cursando por esófago con extremo distal en cuerpo gástrico. Catéter yugular derecho con su extremo distal en la vena cava superior. No se identifican lesiones óseas traumáticas o destructivas.
Impresión diagnóstica: Atelectasias bibasales, la del lóbulo inferior izquierdo de leve menor tamaño. Resto del exámen sin hallazgos de relevancia que consignar.